Tomografía computada de tórax

Hallazgos:
Examen técnicamente adecuado, con buena opacificación de la arteria pulmonar y sus ramas. No se observan defectos de llene en el árbol arterial pulmonar compatibles con trombos. Tronco de la arteria pulmonar de 23 mm de diámetro. Cámaras cardiacas de tamaño conservado, con relación VD/VI < 1. Grandes vasos mediastínicos sin alteraciones. No se observan linfonodos mediastínicos aumentados de tamaño. Superficies pleurales y pericardio sin alteraciones. Tráquea y bronquios principales permeables. Pulmones adecuadamente insuflados, sin imágenes de condensación ni nódulos mayores de 4 mm. Atelectasias subsegmentarias en lóbulo medio, língula y ambos lóbulos inferiores. Esqueleto torácico sin lesiones de aspecto agresivo. Incidentalmente en porciones visibles del abdomen se observan múltiples lesiones de aspecto quístico simple en ambos lóbulos hepáticos, de hasta 48 mm.

Impresión:
Examen sin evidencias de tromboembolismo pulmonar.